DESCRIPCIÓN DE HALLAZGOS: Árbol traqueobronqueal permeable. Pulmones adecuadamente insuflados. Bandas parenquimatosas bibasales. No se observan focos de condensación ni nódulos. Superficies pleurales y pericardio sin alteraciones. Crecimiento de cavidades cardiacas izquierda. Resto del cavidades cardiacas de tamaño normal. Válvula aortica presenta calcificación severa de los velos, y las comisuras, y calcificación moderada del anillo. La aorta ascendente tiene un diámetro de 37 mm y no presenta calcificaciones arco aórtico de calibre normal con calcificación leve al igual que el segmento descendente de la aorta torácica. No se aprecia calcificación de arterias coronarias. Grandes vasos mediastínicos de trayecto y calibre normales. No se observan linfonódos mediastínicos aumentados de tamaño. Esqueleto torácico sin lesiones de aspecto agresivo. No hay contacto directo de la tabla interna del esternón con estructuras cardíacas o grandes vasos del mediastino.
IMPRESIÓN DIAGNÓSTICA: Esclerosis cálcica avanzada valvular aortica , crecimiento de corazón izquierdo.